DESCRIPCIÓN DE HALLAZGOS:
Se observan múltiples defectos endoluminales bilaterales que incluye compromiso de ambas arterias pulmonares en sus segmentos mas distales y las descendentes, apical y posterior del superior derecho, lóbulo medio, anterior del superior izquierdo, língula y bilateralmente también todos los basales. Arteria pulmonar dilatada hasta 3 cms con signos de sobrecarga de ventrículo derecho. Campos pulmonares sin imágenes de condensación No hay derrame pleural ni pericardico. Se identifican algunos nodulillo bilateral menores de 5 mm de aspecto inespecífico.

IMPRESIÓN:
TEP bilateral con signos de hipertensión pulmonar..